TC de tórax

Hallazgos:
En el territorio vascular pulmonar no se observan defectos de llene que sugieran tromboembolismo. El tronco de la arteria pulmonar mide 27 mm. Aorta torácica de trayecto y calibre conservado con artefactos de movimiento en al aorta ascendente. No observo imágenes sospechosas de disección, hematoma intramural o ulcera penetrante. Corazón de tamaño normal. Pericardio sin alteraciones. Linfonodos hiliares y mediastinicos de tamaño normal. Tráquea y bronquios permeables. Parénquima pulmonar de estructura normal, sin focos de condensación. No se observa derrame pleural.

Impresión:
Examen sin hallazgos sugerentes de tromboembolismo pulmonar o síndrome aórtico agudo.